Tomografía computada de tórax
Descripción de hallazgos: Examen técnicamente adecuado, con buena opacificación de la arteria pulmonar y sus ramas. No se observan defectos de llene en el árbol arterial pulmonar compatibles con trombos. Tronco de la arteria pulmonar de 26 mm de diámetro. Cámaras cardiacas de tamaño conservado, con relación VD/VI < 1. Calcificaciones en arterias coronarias. No se observa derrame pericárdico. Aumento del derrame pleural izquierdo, siendo de moderada cuantía. También se observa mayor componente atelectásico del lóbulo inferior izquierdo, siendo prácticamente lobar. Persiste el área hipovascular en el segmento basal posterior, de centro heterogéneo predominantemente hipodensa, sin cambios significativos. No se han definido colecciones en el espesor del parénquima ni niveles líquido aéreos. Similar compromiso atelectásico - condensación en la língula. Grandes vasos mediastínicos de trayecto conservado. Ateromatosis mixta de la aorta y de vasos supraaórticos. Persisten los incontables nódulos y masas pulmonares bilaterales, de distribución al azar, los cuales si bien no muestran cambios significativos de tamaño, algunas de las masas y nódulos de mayor tamaño presentan aumento del vidrio esmerilado circundante, posiblemente por hemorragia. Las lesiones de mayor tamaño se ubican en el segmento basal lateral del lóbulo inferior derecho y en la língula. Adenopatías mediastínicas sin cambios significativos. No se observan lesiones óseas ni infiltrativas evidentes. Secuelas de fracturas costales conocidas. Engrosamiento nodular de las glándulas suprarrenales, sin cambios.
Impresión: Examen sin evidencias de tromboembolismo pulmonar. Aumento del componente atelectásico del lóbulo inferior izquierdo, con área hipovascular, sin cambios significativos. Múltiples nódulos y masas pulmonares compatibles con implantes secundarios, con algunos de ellos que muestran mayor vidrio esmerilado circundante, posiblemente por hemorragia. Adenopatías mediastínicas sin cambios. Moderado derrame pleural izquierdo, que ha aumentado respecto al estudio previo. Ateromatosis aortocoronaria y de vasos supraaórticos.